Informe de TC de tórax
Descripción de hallazgos: Árbol traqueo-bronquial principal permeable. Enfisema centrolobulillar y paraseptal de predominio lóbulos superiores y segmentos apicales de lóbulos inferiores. Nódulo pulmonares de 4 mm en el segmento apical del lóbulo inferior derecho (imagen 148), otro de 3 milímetros en el segmento anterior del lóbulo inferior derecho (imagen 200). otro de 2 mm en el segmento apical del lóbulo superior izquierdo (imagen 73), otro de 2 mm en el segmento posterior del mismo lóbulo (imagen 90) Opacidad de relleno alveolar, de contornos parcialmente limitado, redondeada, de 11 mm basal posterior derecho (imagen 294) asociado a una banda atelectásica y leve dilatación bronquial adyacente. Atelectasia parcial del lóbulo medio con bronquiectasias en su espesor y disminución de volumen leve del lóbulo inferior izquierdo. Bandas atelectásicas subsegmentarias basales izquierdas. Superficies pleurales y pericardio sin alteraciones. Corazón de tamaño levemente aumentado. Aorta torácica y arteria pulmonar de calibre normal. Escasas placas de ateroma en la pared aórtica. No se observan adenopatías hiliares o mediastínicas. Espondilosis de columna dorsal multisegmentaria. Fractura por acuñamiento del cuerpo vertebral de L1 .
Impresión diagnóstica: Pequeños nódulos pulmonares inespecíficos. Opacidad de relleno alveolar de aspecto nodular en la base derecha. Enfisema pulmonar. Atelectasia parcial del lóbulo medio con bronquiectasias, de aspecto crónico. Espondilosis multisegmentaria y fractura por acuñamiento de cuerpo vertebral L1. Ateromatosis de la aorta.